Informe de TC de tórax
Hallazgos: Tráquea y bronquios principales permeables. Engrosamiento bronquial difuso. Leve enfisema pulmonar paraseptal y trazas de centrolobulillar. Opacidades nodulares pequeñas periféricas en vidrio esmerilado, mal definidas en lóbulos superiores. No se observan focos de condensación ni nódulos pulmonares sospechosos. Atelectasia en banda de la língula. Superficies pleurales sin alteraciones. Corazón de tamaño normal. Pericardio fino. Grandes vasos mediastínicos de calibre y trayecto normal. Ateromatosis cálcica de la aorta. No se observan linfonodos mayores de 10 mm. Linfonodos hiliares izquierdos calcificados. Esqueleto torácico sin lesiones traumáticas ni destructivas. Calcificación del lóbulo tiroideo izquierdo. Hígado aumentado de tamaño, densa calcificación periférica del segmento IV, de 7 mm. Colecistolitiasis.
Impresión diagnóstica: Enfisema pulmonar y signos de bronquiolitis respiratoria, posiblemente asociados al hábito tabáquico. Ateromatosis aórtica. Nódulo tiroideo izquierdo. Colelitiasis.